TC de tórax

Descripción de hallazgos:
Artefacto de movimiento. Tráquea y bronquios principales permeables. No se identifican imágenes de condensación ni nódulos pulmonares mayores de 6 mm. Engrosamiento liso de los septos bilateral de aspecto congestivo. Moderado derrame pleural bilateral, sin signos de loculación. Se asocian atelectasias de segmentos posteriores de ambos lóbulos inferiores y subsegmentarias bilaterales en LM, língula y algunas en lóbulos superiores. Respecto a tomografía disponible del 17 septiembre de 2020, el derrame pleural ha aumentado. Corazón de tamaño normal. Calcificaciones coronarias. Mínimo líquido pericárdico. Grandes vasos mediastínicos de calibre y trayecto conservado. La arteria pulmonar mide 24 mm. Placas de ateroma hipodensas y otras calcificadas en arco, aorta descendente y vasos supraaórticos. No se observan linfonodos mediastínicos aumentados de tamaño. Linfonodos calcificados hiliares derechos. Esqueleto torácico sin lesiones infiltrativas. Dilatación difusa del esófago torácico. Varices periesofágicas

Impresión:
Signos de congestión pulmonar. Moderado derrame pleural bilateral que ha aumentado respecto estudio previo disponible. Ateromatosis aórtica, coronaria y supra aórtica.